Informe de TC de tórax

Descripción de hallazgos:
Adecuado contraste de arteria pulmonar y ramas segmentarias. No se observan defectos de llene sugerentes de trombos. Arteria pulmonar a nivel de la bifurcación de calibre normal, mide 30 mm. Cámaras cardiacas aumentadas de tamaño, con crecimiento de las cavidades derechas sin desviación de septo y con relación VD/VI mayor 1. Aumento de calibre de vena cava superior y venas suprahepáticas. Calcificaciones en arterias coronarias. Aorta de calibre conservado, con placas de ateroma parietales. Disminución de calibre de bronquios para lóbulo medio y língula, sin obstrucción, asociados a atelectasias subsegmentarias distales. Resto del árbol bronquial principal permeable. Tenue opacidad pulmonar en vidrio esmerilado difusa bilateral. Imágenes nodulares bilaterales menores de 4 mm. No se observa imágenes de condensación. Leve derrame pleural bilateral. No se observa linfonodos mediastínicos aumentados de tamaño. Foco de esclerosis en cuerpo vertebral T7.

Impresión:
Examen sin evidencias de tromboembolismo pulmonar. Opacidades en vidrio esmerilado bilaterales que pueden traducir cierto grado de edema pulmonar. Atelectasias subsegmentarias en lóbulo medio y língula. Leve derrame pleural bilateral. Cardiomegalia con aumento de tamaño de las cavidades derechas. Ateromatosis aórtica y de arterias coronarias.